TC de tórax
Hallazgos: Árbol traqueo-bronquial principal permeable. No se identifican imágenes de condensación. Pequeñas opacidades nodulares de 4 y 5 mm en lóbulo superior izquierdo (imagen 224 y 204 respectivamente), sin cambios significativos. Nódulos calcificados de 2 mm paracisural derecho y en lóbulo inferior izquierdo, benignos. Persisten las incipientes opacidades reticulares en el aspecto basal y posterior de ambos lóbulos inferiores algo mayor a derecha, no desapareciendo completamente en la adquisición en prono y que no han variado significativamente. Dos Imágenes quísticas aéreas en el aspecto posterior del segmento apical del lóbulo superior derecho, posiblemente enfisematosas. Grandes vasos mediastínicos de calibre y trayecto conservados. Superficies pleurales y pericardio sin alteraciones. Corazón de tamaño normal. No se identifica linfonodos mediastínicos mayores de 10 mm. Linfonodo hiliar derecho de 9 mm. Esqueleto torácico sin lesiones de aspecto destructivo ni infiltrativo evidentes.
Impresión: Pequeñas opacidades nodulares de naturaleza indeterminadas, estables. Incipientes opacidad articulares basales posteriores, sin cambios.